Tomografía computada de tórax

Hallazgos:
Árbol traqueo-bronquial principal permeable. Pulmones adecuadamente insuflados, sin imágenes de condensación ni nódulos mayores a 3 mm. Bandas atelectásicas subsegmentarias bibasales. Superficies pleurales y pericardio sin alteraciones. Corazón de tamaño normal. Grandes vasos mediastínicos de trayecto y calibre normales. Ateromatosis cálcica aórtica No se observan linfonodos mediastínicos aumentados de tamaño. Cambios degenerativos en vértebras dorsales, con osteofitos anteriores.

Impresión:
Examen sin evidencias de diseminación intratoracica. Ateromatosis cálcica aortica.